Informe de TC de tórax

Hallazgos:
Examen técnicamente adecuado, con buena opacificación de la arteria pulmonar y sus ramas. No se observan defectos de llene en el árbol arterial pulmonar compatibles con trombos. Tronco de la arteria pulmonar de 28 mm de diámetro. Árbol traqueo-bronquial principal permeable. Numerosas imágenes en árbol en brote en ambos campos pulmonares en forma difusa, junto con pequeños nódulos predominantemente centrolobulillares con aspecto de bronquiolitis; asociado a engrosamiento peribronquial e impactación mucosa. Se observan también áreas en vidrio esmerilado en ambos lóbulos superiores. No se observan focos de condensación. Adenopatías mediastínicas a nivel paratraqueal derecho, subcarinal y la mayor de 15 mm de diámetro menor a nivel de la ventana aorto-pulmonar. Adenopatías hiliares bilaterales de hasta 15 mm. No se observa derrame pleural ni pericárdico. Esqueleto torácico sin lesiones.

Impresión:
Hallazgos sugerentes de bronquiolitis infecciosa difusa multifocal. Adenopatias hiliares y mediastínicas.